Informe de TC de tórax
Hallazgos: Examen técnicamente adecuado, con buena opacificación de la arteria pulmonar y sus ramas. No se observan defectos de llene en el árbol arterial pulmonar compatibles con trombos. Tronco de la arteria pulmonar de 36 mm de diámetro. Corazón de tamaño normal. Raíz aórtica, aorta ascendente y arco aórtico de trayecto y calibre conservado. Aneurisma de aorta descendente de hasta 55 mm en su tercio medio, en relación a una disección que se inicia inmediatamente después de la emergencia de la arteria subclavia izquierda. Lumen falso con flujo lento. El lumen verdadero es amplio, de menor calibre en la región distal adyacente a la endoprótesis. Ateromatosis aórtica y coronaria Normal emergencia de los tronco supraaórticos, sin evidencia de disección o trombo. No se observan linfonodos mediastínicos aumentados de tamaño. Superficies pleurales y pericardio sin alteraciones. Árbol traqueo-bronquial principal permeable. Pulmones adecuadamente insuflados, opacidad en vidrio esmerilado y banda parenquimatosa en el segmento superior del lóbulo inferior derecho asociado a bronquiectasias. Esqueleto torácico sin lesiones.
Impresión: Examen sin evidencias de tromboembolismo pulmonar. Disección aórtica Stanford B sin signos de complicación. Dilatación de aorta descendente. Dilatación del tronco de la arteria pulmonar puede corresponder a hipertensión pulmonar. Ateromatosis aórtica y coronaria.